Informe de TC de tórax
Antecedentes clínicos: Sepsis de foco cutáneo.
Hallazgos: Tráquea y bronquios permeables. No se observan focos de condensación. Atelectasias subsegmentarias basales bilaterales. Mínimo derrame pleural bilateral. Aorta torácica y arteria pulmonar de calibre conservado. Vía venosa en el tronco venoso braquiocefálico derecho. Corazón levemente aumentado de tamaño expensas del VI. Linfonodos hilio mediastínico tamaño normal. Estructura ósea sin lesiones destructivas o infiltrativas. Cuerpo extraño en la región dorsal derecha.
Impresión: Mínimo derrame pleural bilateral. Corazón levemente aumentado de tamaño.